TOMOGRAFÍA COMPUTADA DE TÓRAX
HALLAZGOS: Árbol tráqueo-bronquial principal permeable. Grandes vasos mediastínicos de trayecto y calibre normal. No se observa linfonodos mediastínicos aumentados de tamaño. Corazón de tamaño normal. Pulmones bien insuflados, sin focos de condensación. Pequeños focos en vidrio esmerilado basales izquierdos de aspecto inespecífico. Banda atelectásica basal izquierda. No se observa derrame pleural.
IMPRESIÓN: Examen sin hallazgos patológicos.